Tomografía computada de tórax
Hallazgos: Vía aérea principal permeable. No se observan imágenes de condensación. Opacidades en vidrio esmerilado periféricas en los lóbulos inferiores, de aspecto atelectásico. Pequeño nódulo pulmonar de 3 mm en el segmento lingular superior. No se observa derrame pleural ni neumotórax. Grandes vasos mediastínicos de calibre normal. Corazón de tamaño normal. Linfonodos mediastínicos de tamaño normal. En ventana ósea, no se observan lesiones traumáticas del esqueleto torácico.
Impresión: Examen sin hallazgos significativos.